INFORME DE TC DE TÓRAX
HALLAZGOS: Examen técnicamente adecuado, con buena opacificación de la arteria pulmonar y sus ramas. No se observan defectos de llene del árbol arterial pulmonar, compatibles con trombos Tronco de la arteria pulmonar de 26 mm de diámetro. Cámaras cardiacas de tamaño conservado, con relación VD/VI < 1. Grandes vasos mediastínicos sin alteraciones. No se observan linfonodos mediastínicos aumentados de tamaño. Superficies pleurales y pericardio sin alteraciones. Árbol traqueo-bronquial principal permeable. Campos pulmonares sin imágenes de condensación. Nódulo con atenuación en vidrio esmerilado en el LSI de 6 mm (imagen 72). Esqueleto torácico sin lesiones traumáticas ni infiltrativas evidentes. Quiste hepático de 10 mm en el lóbulo caudado.
IMPRESIÓN: Examen sin signos de tromboembolismo pulmonar. Pequeño nódulo subsólido en el LSI.